Tomografía computada de tórax

Hallazgos:
Traqueostomía posicionada a 26 mm de la carina, con algunas secreciones traqueales distales. Catéteres venosos derecho e izquierdo en vena cava superior y sonda enteral con extremo distal infradiafragmático, sin cambios. Disminución del mínimo neumotórax apical izquierdo. Atelectasia parcial de los lóbulos inferiores, discretamente menor a derecha. Moderado derrame pleural derecho y leve a izquierda, con disminución a derecha. Contenido hemático extrapleural basal izquierdo con extensión periaórtica descendente, sin cambios. Corazón de tamaño normal. No se observa derrame pericárdico. Dilatación y defecto central hipodenso de llenado en el lumen de la vena yugular interna derecha. Cambios postquirúrgicos con defecto diafragmático posteromedial izquierdo, ascenso del tejido adiposo omental al tórax y líquido periaórtico descendente, sin cambios significativos. No se observa linfonodos mayores de 10 mm. No se evidencia nuevas lesiones óseas traumáticas ni destructivas. Persistencia del edema de las partes blandas toracoabdominales izquierdas.

Impresión:
Disminución del mínimo neumotórax izquierdo. Leve menor cuantía del derrame pleural a derecha. Signos de trombosis venosa profunda de aspecto reciente yugular interna derecha. Resto del estudio sin cambios significativos.